Informe de TC de tórax
Hallazgos: Árbol traqueo-bronquial principal permeable. Pulmones adecuadamente insuflados, sin imágenes de condensación. Pequeño nódulo peribronquiolar en el segmento basal lateral del LID sin cambios (imagen 205). No han aparecido otros nódulos pulmonares. Se han resuelto las pequeñas opacidades centrolobulillares del lóbulo inferior derecho. Superficies pleurales y pericardio sin alteraciones. Corazón de tamaño normal. Grandes vasos mediastínicos de trayecto y calibre normales. No se observan linfonodos mediastínicos ni axilares aumentados de tamaño. Esqueleto torácico sin lesiones traumáticas. Cambios degenerativos de columna dorsal. Lesiones escleróticas de aspecto no agresivo en los arcos costales izquierdos 4to y 9no, sin cambios. Reservorio de quimioterapia en región pectoral derecha, con extremo distal del catéter en vena cava superior.
Impresión: Examen sin evidencias de diseminación torácica. Resolución de los signos de bronquiolitis infecciosa. Resto del estudio sin cambios significativos.